Informe de TC de tórax
Descripción de hallazgos: En este estudio sin técnica angiográfica, persiste imagenes compatibles con tromboembolismo comprometiendo a la rama posterior de LSD, y basales posterior y lateral del LID. El tronco de arteria pulmonar es de calibre normal. Corazón aumentado de tamaño, con crecimiento de cavidades izquierdas. Cánula de traqueostomía bien posicionada, bronquios principales permeables con ocupación de los bronquios para LII, probablemente impactación mucosa. Pulmones poco insuflados, foco periférico bien delimitado hipodenso posterior del LSD con aspecto de infarto pulmonar. Atelectasia parcial de segmentos basales de ambos lóbulos inferiores. Derrame pleural bilateral, de leve cuantía. Sonda enteral por esófago torácico con extremo distal infradiafragmático. No se demostró adenopatías mediastínicas. Tiroides marcadamente heterogénea y con nódulo calcificado a izquierda.
Impresión: Tromboembolismo pulmonar en evolución. Impactación mucosa en bronquios para el LII. Cardiomegalia con crecimiento de cavidades izquierdas. Bocio nodular.